TC de tórax
Hallazgos: Arbol tráqueo bronquial principal permeable. No se observa nódulos pulmonares. Nódulo de 4 mm. de diámetro en el segmento anterior del lóbulo superior izquierdo, adyacente a la arteria pulmonar. Linfonodos paratraqueales bilaterales, menores de 10 mm de diámetro en el eje menor. Abundantes placas calcificadas en las paredes aórticas. Cámaras cardiacas de tamaño normal. Engrosamiento parietal concéntrico del esófago en su tercio medio, en un trayecto de aproximadamente 4.5 cm., aproximadamente a la altura de la carina. No se observa imágenes sugerentes de invasión de estructuras vecinas. No se observa derrame pleural. Pequeña hernia diafragmática posterior bilateral.